Descripción de hallazgos: Árbol tráqueo bronquial permeable. Grandes vasos mediastínicos de trayecto y calibre normal. Placa aislada cálcica a nivel del arco aórtico. Pulmones adecuadamente insuflados, sin imágenes de condensación, con bandas atelectásicas subsegmentarias bi basales. No se observan nódulos pulmonares. No se observan linfonodos mediastínicos aumentados de tamaño. Corazón de tamaño normal. No se observa derrame pericárdico.
Impresión diagnóstica: Examen sin signos de diseminación de enfermedad de base.